HALLAZGOS: Examen técnicamente adecuado, con buena opacificación de la arteria pulmonar y sus ramas. Defecto de llene en rama de arteria pulmonar derecha para el segmento anterior del lóbulo superior derecho y el segmento medial del lóbulo medio, compatible con trombo. Tronco de la arteria pulmonar mide 26 mm de diámetro. Cámaras cardiacas de tamaño conservado, con relación VD/VI < 1. Grandes vasos mediastínicos sin alteraciones. Calcificaciones coronarias. No se observan linfonodos mediastínicos aumentados de tamaño. Sin derrame pericárdico. Neumomediastino en moderada cuantía. Derrame pleural bilateral, mayor a derecha, con atelectasias pasivas de ambos lóbulos inferiores. Árbol traqueo-bronquial principal permeable. Pulmones adecuadamente insuflados, sin imágenes de condensación ni infarto. Esqueleto torácico sin lesiones traumáticas ni infiltrativas evidentes. Reservorio subcutáneo en pared torácica superior izquierda con extremo distal en vena cava superior. En cortes visibles de abdomen se observa neumoperitoneo leve, hígado con cambios postquirúrgicos, catéter de drenaje con extremo distal perihepático derecho y escaso líquido perihepático y periesplénico.
IMPRESIÓN DIAGNÓSTICA: Tromboembolismo pulmonar segmentario de ramas de la arteria pulmonar para el segmento anterior del lóbulo superior derecho y el segmento medial del lóbulo medio, sin signos de sobrecarga ventricular derecha. Neumomediastino en moderada cuantía. Derrame pleural bilateral mayor a derecha, con atelectasias pasivas de ambos lóbulos inferiores. Se comunica personalmente a médicos tratantes, Dra. [NOMBRE] y Dr. [NOMBRE], aproximadamente a las 22:30 horas del día 16 de junio.